Hallazgos: Tráquea y bronquios permeables. Granulomas calcificados derechos. No se observan nódulos pulmonares sospechosos. Grandes vasos de calibre normal. Corazón de tamaño normal. Persisten las adenopatías en las cadenas mamarias, región subcarinal, paracardiacas,. paraesofágica y periaórticas de similar tamaño que en examen previo de Septiembre. La adenopatía paracardiaca medida previamente mide 16 mm de diámetro menor. Leve derrame pleural bilateral.
Impresión: Adenopatías mediastínicas y en las cadenas mamarias, sin variaciones significativas. Leve derrame pleural.